TOMOGRAFÍA COMPUTADA DE TÓRAX

DESCRIPCIÓN DE HALLAZGOS:
Tubo endotraqueal con extremo distal a 4 cm de la carina. Grandes vasos mediastínicos de trayecto y calibre normal. Derrame pleural bilateral moderado a severo, mayor a derecha, asociado a condensación y atelectasia global de ambos lóbulos inferiores. En el parénquima pulmonar se observan múltiples imágenes nodulares centrolobulillares bilaterales de predominio en lóbulos superiores, algunas confluentes conformando focos de condensación. Aumento de grosor del intersticio axial y periférico. Corazón aumentado de tamaño, con crecimiento biauricular. Calcificaciones en el plano de la válvula mitral. Múltiples adenopatías mediastínicas, de hasta 29 mm en región subcarinal.

IMPRESIÓN:
Extenso compromiso parenquimatoso nodular de predominio centrolobulillar sugerente de compromiso infeccioso.Considerar dentro de los diagnósticos diferenciales etiología micótica, TBC. Derrame pleural bilateral moderado a severo asociado a focos de condensación atelectásicos. Cardiomegalia con crecimiento biauricular Adenopatías mediastínicas.